Descripción de hallazgos:
Secuelas de traqueostomía. Bronquiectasias y contenido con aspecto de secreciones en bronquios para el lóbulo medio. Condensación y atelectasia del segmento medial lóbulo medio, de mayor tamaño que en examen previo. Sin nódulos pulmonares mayores de 4 mm. Atelectasias subsegmentarias en lóbulos inferiores. Escasos cambios fibróticos pulmonares anteromediales en los lóbulos superiores. Superficies pleurales y pericardio sin alteraciones. Corazón de tamaño normal. Grandes vasos mediastínicos de trayecto y calibre normales. No se observa linfonodos mediastínicos aumentados de tamaño. Esqueleto torácico sin lesiones traumáticas ni infiltrativas evidentes. Reservorio de quimioterapia en pared torácica derecha con catéter con extremo distal en vena cava superior. Nódulo calcificado de 6 mm mamario derecho.

Impresión:
Condensación y atelectasia parcial del lóbulo medio, de mayor tamaño en examen previo. Resto sin cambios significativos.